TOMOGRAFÍA COMPUTADA DE TÓRAX
HALLAZGOS: Se ha instalado una cánula de traqueostomía bien situada. Vía aérea central permeable. Disminución de la densidad de los múltiples focos de vidrio esmerilado y de condensación bilaterales, con persistencia de condensación-atelectásica en LII y língula, de menor tamaño que en estudio previo. Reexpansión casi completa del LID. Disminución de tamaño de las adenopatías paratraqueales e hiliares derechas, actualmente de hasta 11 mm. Dilatación biauricular, sin cambios. Relación VD/VI < a 1. No se observa derrame pericárdico. Aorta ascendente de hasta 42 mm, sin cambios. Restantes segmentos de calibre normal. Persiste la dilatación del tronco de la arteria pulmonar, mide 40 mm. Se observa defectos de llene parciales y centrales en ramas para los segmentos apical y posterior del LSD. Ya no se observa adenopatías mediastínicas. Se ha retirado los catéteres venosos yugular derecho y subclavio derecho. Se ha instalado catéter venoso de inserción periférica izquierdo con extremo distal en unión cavo-braquicefálica. Sonda enteral con extremo distal en cuerpo gástrico.
IMPRESIÓN: Tromboembolismo pulmonar segmentario del LSD, de aspecto agudo y sin signos agregados de sobrecarga derecha. Persiste la dilatación del tronco de la arteria pulmonar y biauricular, sin cambios. Significativa regresión de los focos nemónicos bilaterales, con persistencia de condensaciones-atelectásicas en LII y língula. Reexpansión casi completa del LID. Resto del estudio sin cambios significativos.